TOMOGRAFÍA COMPUTADA DE TÓRAX
DESCRIPCIÓN DE HALLAZGOS: Tráquea y bronquios permeables. No se observan focos de condensación ni nódulos sospechosos. Superficies pleurales normales, sin derrame. Corazón y grandes vasos sin cambios. Vía venosa con extremo en vena cava superior. No se observan signos de tromboembolismo pulmonar actual. Corazón de tamaño normal. Persiste adenopatía periesofágica similar a estudios previos, mide 20 mm en el eje anteroposterior. También persisten las adenopatías cervicales inferiores bilaterales, han disminuido de tamaño al comparar con estudio de febrero (parcialmente comparable con estudio de abril). Miden en 25 y 14 mm a derecha e izquierda respectivamente (medían 30 y 21 mm). Estructura ósea sin lesiones infiltrativas.
IMPRESIÓN: Adenopatía periesofágica sin variaciones. Disminución de tamaño de las adenopatías cervicales inferiores al comparar con estudio de febrero.